Tomografía computada de tórax

Hallazgos:
Examen técnicamente adecuado, con buena opacificación de la arteria pulmonar y sus ramas. No se observan defectos de llene en el árbol arterial pulmonar compatibles con trombos. Tronco de la arteria pulmonar de 30 mm de diámetro. Cardiomegalia, con relación VD/VI < 1. Dilatación de la aorta ascendente hasta 45 mm de calibre, que se extiende hasta el nacimiento de los vasos cervicales. Hacia distal la aorta presenta calibre normal. Ateromatosis aórtica. Restantes grandes vasos mediastínicos sin alteraciones significativas. No se observan linfonodos mediastínicos aumentados de tamaño. Algunos linfonodos hiliares bilaterales de hasta 8 mm. Superficies pleurales y pericardio sin alteraciones. Árbol traqueo-bronquial principal permeable. Pulmones hipoinsuflados, sin imágenes de condensación ni nódulos mayores de 4 mm. Atelectasias subsegmentarias y áreas parcheadas de opacidad en vidrio esmerilado bilaterales, que pueden estar en contexto de insuflación. Esqueleto torácico sin lesiones infiltrativas evidentes.

Impresión diagnóstica:
Examen sin evidencias de tromboembolismo pulmonar agudo. Aumento de calibre dentro de la arteria pulmonar que puede traducir hipertensión pulmonar. Dilatación aneurismática de la aorta ascendente. Ateromatosis aórtica. Algunas adenopatías hiliares bilaterales.